TOMOGRAFÍA COMPUTADA DE TÓRAX

HALLAZGOS:
Arbol traqueo-bronquial principal permeable. Imágenes reticulares finas, asociadas a bronquiectasias y bronquiolectasias por tracción, áreas en vidrio esmerilado y panalización de distribución preferentemente periférica y basal. Dos nódulos calcificados de hasta 3 mm (imagen 86) en língula. Superficies pleurales y pericardio sin alteraciones. Corazón aumentado de tamaño. Grandes vasos mediastínicos de trayecto normal. El tronco de la arteria pulmonar está levemente aumentado de calibre, mide 32 mm. Ateromatosis cálcica de la aorta y troncos supraaórticos. Linfonodos mediastínicos de hasta 9 mm. Esqueleto torácico sin lesiones traumáticas ni destructivas. Suturas de esternotomía continuas en esternón. Colelitiasis.

IMPRESIÓN:
Fibrosis pulmonar con patrón UIP. Cardiomegalia. Ateromatosis aórtica. Colelitiasis.